Hallazgos: Vía aérea principal permeable. No se identifican focos de condensación ni nódulos pulmonares sospechosos. Superficies pleurales lisas. No se observa derrame pleural. Corazón de tamaño normal. Grandes del mediastino de calibre normal. No se observan adenopatías mediastínicas. Esqueleto torácico sin alteraciones.
Impresión: Examen sin hallazgos patológicos.